TC DE TÓRAX

HALLAZGOS:
Examen técnicamente adecuado, con buena opacificación de la arteria pulmonar y sus ramas. No se observan defectos de llene en el árbol arterial pulmonar compatibles con trombos. Tronco de la arteria pulmonar de 25 mm de diámetro. Cámaras cardiacas de tamaño conservado, con relación VD/VI menor a 1. Superficie pericárdica sin alteraciones. Grandes vasos mediastínicos de calibre conservados. Arco aórtico bovino como variante anatómica. No se observan linfonodos mediastínicos ni axilares aumentados de tamaño. No se observa derrame pleural. Árbol traqueo-bronquial principal permeable. Múltiples opacidades parenquimatosas en vidrio esmerilado, con compromiso de todos los lóbulos pulmonares, de distribución periféricas, peribroncovasculares y con mayor compromiso en ambos lóbulos inferiores, asociado a focos de condensación y bandas parenquimatosas. En el esqueleto torácico no se observan lesiones óseas destructivas.

IMPRESIÓN DIAGNÓSTICA:
Examen sin evidencias de tromboembolismo pulmonar. Neumopatía multifocal, con hallazgos altamente sospechosa de neumonía por COVID 19.